Informe de TC de tórax

Hallazgos:
Vía aérea permeable. Cambios postquirúrgicos en el pulmón derecho. Los nódulos descritos en el segmento basal lateral del lóbulo inferior derecho se mantienen sin cambios respecto a estudio previo (imagen 170 y 189). Otro pequeño nódulo en el lóbulo medio, de 2 mm (imagen 150), sin cambios respecto a estudio previo. Derrame pleural laminar derecho, sin cambios. Corazón de tamaño normal. Pericardio sin alteraciones. Grandes vasos mediastínicos de trayecto y calibre normal. El tronco de la arteria pulmonar mide 22 mm. Ateromatosis calcificada del arco aórtico y vasos supraaórticos. Catéter de quimioterapia con extremo distal en vena cava superior. No se observan linfonodos mediastínicos aumentados de tamaño. Leve engrosamiento parietal esofágico. Nódulos tiroideos. Secuela de fractura costal derecha. Espondilosis dorsal. No se observan lesiones óseas de aspecto agresivo.

Impresión:
Control de nódulos pulmonares, sin cambios respecto a estudio previo. Cambios postquirúrgicos del pulmón derecho. Derrame pleural laminar derecho de aspecto residual. Ateromatosis aórtica.